Informe de TC de tórax
Descripción de hallazgos: Árbol tráqueo-bronquial principal permeable. Tubo endotraqueal con extremo a 46 mm de la carina. Signos de regresión parcial del foco de condensación central del lóbulo medio. La condensación y atelectasia del lóbulo inferior derecho no ha variado significativamente de tamaño. Leve regresión de la condensación del lóbulo inferior izquierdo, con disminución del compromiso de su segmento superior. Ha aparecido una extensa densidad en vidrio esmerilado en la língula. Hidroneumotórax derecho loculado, de similar cuantía que en estudio previo. Las imágenes densas en su espesor han disminuido de cuantía. Mínimo derrame pleural izquierdo. No se observa linfonodos mediastínicos aumentados de tamaño. Grandes vasos mediastínicos de calibre normal. Arteria subclavia derecha aberrante con trayecto retroesofágico. Arterias carótidas comunes con origen común. Calcificaciones parietales aórticas, en troncos arteriales supraaórticos y en arterias coronarias. Corazón de tamaño normal. Vía venosa subclavia izquierda con extremo distal en vena yugular interan ipsilateral y vía venosa yugular derecha con extremo en vena cava superior. Esófago algo distendido, con contenido líquido. Sonda esofágica avanzada hasta estómago. Edema en el plano celular subcutáneo de la pared torácica y mínimo enfisema de partes blandas a derecha.
Impresión: Condensación y atelectasia del lóbulo inferior derecho sin cambios. Regresión parcial del foco de condensación del lóbulo medio y del lóbulo inferior izquierdo. Aparición de vidrio esmerilado lingular, que puede tener origen inflamatorio-infeccioso. Hidroneumotórax derecho sin cambios significativos. Mínimo derrame pleural izquierdo. Resto del estudio sin variaciones significativas.